Tomografía computada de tórax

Hallazgos:
Examen técnicamente adecuado con buena opacificación de la arteria pulmonar y sus ramas. No se observa defectos de llene en el árbol arterial pulmonar compatibles con trombos. Tronco de la arteria pulmonar de 33 mm de diámetro. Ventrículo derecho aumentado de tamaño, con relación VD/VI >1. Calcificaciones coronarias. Aorta descendente dilatada, con prótesis en su interior, sin signos de complicación, mide 42 mm de diámetro mayor, presenta placas de ateroma calcificadas parietales. No se observa linfonodos mediastínicos aumentados de tamaño. Linfonodo hiliar derecho de 11 mm. Leve aumento de densidad del tejido adiposo del mediastino de aspecto postquirúrgico. No se observa colecciones. Superficies pleurales y pericardio sin alteraciones. Árbol traqueo-bronquial principal permeable. Pulmones sin imágenes de condensación ni nódulos sospechosos, con áreas de enfisema paraseptal y centrolobulillar de predominio basal izquierdo y apical derecho. Esqueleto torácico sin lesiones traumáticas ni infiltrativas evidentes. Alambres de esternotomía continuos. Electrodos epicárdicos. Lesiones de aspecto quístico en el segmento V hepático y en el riñón derecho.

Impresión:
Examen sin evidencias de tromboembolismo pulmonar agudo. Signos de hipertensión pulmonar. Dilatación de la aorta descendente, con endoprotesis. Enfisema pulmonar caudado. Ateromatosis aortocoronaria.